TC DE TÓRAX

DESCRIPCIÓN DE HALLAZGOS:
Árbol traqueo bronquial principal permeable. El examen confirma un compromiso pulmonar difuso, caracterizado por extensas áreas de aumento de la densidad en vidrio esmerilado, alternadas con áreas de atrapamiento aéreo, determinando un patrón de atenuación en mosaico, asociado a focos de densidades reticulares y bronquiectasias por tracción de distribución preferentemente peribroncovascular. No observo áreas de panalización. Múltiples adenopatías en región paratraqueal inferior y subcarinal y aortopulmonar de hasta 10 mm de diámetro menor. Aorta torácica de calibre normal. Arteria pulmonar aumentada de calibre de hasta 3.6 cm. Corazón de tamaño normal. No hay alteraciones pericárdicas. Pectus excavatum. No observo derrame pleural. Los cortes que incluyen abdomen muestran una imagen calcificada lineal en el área de la vesícula biliar.

IMPRESIÓN:
Enfermedad pulmonar difusa, con elementos de fibrosis, el patrón es muy sugerente de una neumonitis por hipersensibilidad. Signos de hipertensión pulmonar.